Descripción de hallazgos:
Vía aérea principal permeable. Leve a moderado enfisema centroacinar. No se observa focos de condensación ni nódulos sospechosos. En el aspecto anterolateral de los lóbulos superiores se evidencia algunas opacidades reticulares periféricas, asociado a bronquiolectasias por tracción, traduciendo escasos cambios fibróticos, inespecíficos. Atelectasias subsegmentarias en el lóbulo inferior izquierdo, adyacentes a las fracturas costales antiguas. No se identifica derrame pleural ni pericárdico. Corazón de tamaño normal. Ateromatosis coronaria. Grandes vasos mediastínicos de calibre normal. Ateromatosis aórtica y de vasos supraaórticos. No se observan linfonodos mediastínicos aumentados de tamaño. Esqueleto torácico sin lesiones de aspecto infiltrativo. Fracturas antiguas bilaterales de los arcos costales medios, que comprometen el aspecto anterior a derecha y lateral a izquierda. En las porciones visibles del abdomen se identifican quistes parapiélicos izquierdos como hallazgo incidental.

Impresión:
Los hallazgos descritos en lóbulos superiores son inespecificos. Correlacionar clinicamente. Leve a moderado enfisema pulmonar. Fracturas costales bilaterales antiguas. Ateromatosis aortocoronaria y de vasos supraaórticos.